Descripción de hallazgos:
Examen técnicamente adecuado, con buena opacificación de la arteria pulmonar y sus ramas. No se observa defectos de llenado en el árbol arterial pulmonar compatibles con trombos. Tronco de la arteria pulmonar de 27 mm de diámetro. Cámaras cardiacas de tamaño conservado, con relación VD/VI < 1. No ha aparecido derrame pericárdico. Calcificación del anillo de la válvula mitral. Ateromatosis aortocoronaria. No han aparecido linfonodos mediastínicos aumentados de tamaño. Árbol traqueo-bronquial principal permeable. Pulmones poco insuflados. Han aparecido múltiples opacidades en vidrio esmerilado y pequeños focos de condensación bilaterales, en todos los lóbulos, periféricos y peribroncovasculares, de predominio en lóbulos superiores. Atelectasias en los segmentos basales de los lóbulos inferiores. Aumento del derrame pleural bilateral, actualmente es de cuantía moderada, mayor a derecha, este último presenta algunos contornos convexos en el lóbulo inferior. Catéter central periférico derecho con extremo distal en vena cava superior. Resto de estudio sin nuevos hallazgos relevantes que consignar.

Impresión diagnóstica:
Hallazgos altamente sugerentes de neumonía COVID-19. Derrame pleural bilateral moderado, mayor a derecha, este último con incipientes signos de loculación. Sin evidencias de tromboembolismo pulmonar. Resto de estudio sin cambios.